TC de tórax
Descripción de hallazgos: Árbol traqueo-bronquial principal permeable. No se observa focos de condensación. Bandas atelectásicas bibasales. Opacidades reticulares subpleurales en zonas de declive, más evidentes a derecha, pueden estar dadas por fenómenos hipoventilatorios. Mínimo derrame pleural derecho. Pericardio sin alteraciones. Corazón de tamaño normal. Grandes vasos mediastínicos de trayecto y calibre normales. No se observan linfonodos mediastínicos aumentados de tamaño. Se identifican múltiples fracturas costales derechas en los arcos posteriores de la primera, segunda, tercera y cuarta, presentando estas dos últimas un desplazamiento de hasta 2 mm.
Impresión: Fracturas costales en el primer, segundo, tercer y cuarto arco posterior, con desplazando significativo en la tercera y cuarta costilla. Mínimo derrame pleural derecho.